Hallazgos:
Árbol traqueo-bronquial principal permeable, con discreto engrosamiento de las paredes bronquiales, mayor a derecha. Bandas atelectásicas basales derechas. Pequeños nódulos pulmonares de 3 mm en el lóbulo medio, de naturaleza indeterminada (imágenes 152 y 154). No se observan imágenes de condensación. Superficies pleurales y pericardio sin alteraciones. Corazón de tamaño normal. Grandes vasos mediastínicos de trayecto y calibre conservados. No se observan linfonodos mediastínicos aumentados de tamaño. Esqueleto torácico sin lesiones óseas de aspecto agresivo.

Impresión:
Leve engrosamiento bronquial, mayor derecha, posiblemente en contexto de enfermedad de la vía aérea. Bandas atelectásicas basales derechas. Nódulos pulmonares derechos, de naturaleza indeterminada.